Tomografía computada de tórax
Descripción de hallazgos: Tráquea y bronquios principales permeables. Moderado derrame pleural izquierdo, con realce lineal de ambas hojas pleurales, y zonas de loculación hacia aspecto posterior y superior, aspecto sugerente de empiema. Atelectasia, con bronquios y vasos permeables, del lóbulo inferior izquierdo y parte del segmento apical posterior del lóbulo superior izquierdo. Aorta torácica de calibre normal con calcificación leve del arco. Arteria pulmonar de calibre conservado, permeable en segmentos proximales. Atelectasia pasiva parcial de segmentos basales de lóbulo inferior derecho. Múltiples atelectasias subsegmentarias en ambos campos. Opacidad nodular de forma irregular en el lóbulo superior derecho, de 6 mm (imagen 24). Ganglios aumentados de tamaño en compartimentos mediastínicos paratraqueal derecho, subcarinal, y subaórtico de hasta 12 mm, no confluentes.
Impresión: Derrame pleural izquierdo, que impresiona organizado, con características de empiema. Atelectasia pasiva extensa lóbulo inferior izquierdo. Adenopatía mediastínica posiblemente reactivas. Opacidad nodular en lóbulo superior derecho que se sugiere controlar.